Hallazgos: Árbol tráqueo-bronquial principal permeable. No se observan imágenes de condensación. No se observan nódulos pulmonares sospechosos. Superficies pleurales normales, sin derrame. Corazón de tamaño normal. Pericardio sin alteraciones. Grandes vasos mediastínicos de trayecto y calibre normal. Tronco de arteria pulmonar de calibre normal, mide 28mm. No se observa linfonodos mediastínicos aumentados de tamaño. Esqueleto torácico sin lesiones traumáticas ni infiltrativas evidentes.
Impresión diagnóstica: Examen sin hallazgos sugerentes de compromiso secundario del tórax.